Informe de TC de tórax

Hallazgos:
Vía aérea central permeable. Enfisema paraseptal y centrolobulillar de predominio en lóbulos superiores. No se observan imágenes de condensación. Pequeños nódulos pulmonares bilaterales menores de 4 mm, algunos de ellos calcificados. No se observa derrame pleural ni neumotórax. Grandes vasos mediastínicos de trayecto y calibre normal. Corazón de tamaño normal, con calcificaciones en las arterias coronarias. No se observa linfonodos mediastínicos aumentados de tamaño.

Impresión:
Enfisema pulmonar. Ateromatosis cálcica de arterias coronarias.